TC de tórax
Hallazgos: Tráquea y bronquios principales permeables, de calibre normal. Alteración difusa de la arquitectura del parénquima pulmonar caracterizada por opacidad reticular intra lobulillar, bronquiectasias por tracción, quistes parenquimatosos aislados sin constituir panal, y mínimo enfisema hacia lóbulos superiores. Nódulo peribronquial de la LSI de 7 mm (imagen 55). Corazón y grandes vasos del mediastino de calibre normal. Calcificación severa del arco aórtico y arterias coronarias. Como variante se observa infiltración adiposa del septo interauricular, y en las paredes de la aurícula izquierda.
Impresión: Enfermedad pulmonar difusa fibrosa de patrón no consistente con UIP. Nódulo pulmonar de aspecto indeterminado, se sugiere controlar. Ateromatosis aortocoronaria.